Informe de TC de tórax
Descripción de hallazgos: Árbol traqueo bronquial principal permeable. Pequeño divertículo traqueal No se observa focos de condensación ni nódulos sospechosos. Nódulo calcificado de 3 mm en el lóbulo inferior izquierdo, benigno. Superficies pleurales y pericardio sin alteraciones. Corazón de tamaño normal. Calcificación coronaria izquierda. Grandes vasos mediastínicos de trayecto y calibre normales. Placas de ateroma calcificadas parietales aórticas escasas. Presencia de escaso tejido tímico en mediastino anterior, inespecífico. No se observa linfonodos mediastínicos aumentados de tamaño. Esqueleto torácico sin lesiones traumáticas ni destructivas. Algunos divertículos en las porciones visibles del colon, sin signos de complicación.
Impresión: Ateromatosis aortocoronaria.